Informe de TC de tórax
Hallazgos: Examen técnicamente adecuado, con adecuada opacificación de la arteria pulmonar y sus ramas. No se identifican defectos de llene en el árbol arterial pulmonar. El tronco de la arteria pulmonar mide 23 mm. Corazón de tamaño normal, con relación VD/VI menor a 1. Pericardio sin alteraciones. No se observa derrame pericárdico. Grandes vasos mediastínicos de trayecto y calibre conservados. Tenues placas calcificadas aórticas. Adenopatías de 10 y 6 mm (imagen 259) subcisurales derechas. Árbol traqueo-bronquial principal permeable. Atelectasias subsegmentarias bibasales. No se observa focos de condensación. Nódulo de 4 mm en el segmento basal anterolateral del lóbulo inferior izquierdo (imagen 244) y nódulo de 2 mm en el segmento basal lateral del lóbulo inferior derecho (imagen 254). También se observa la presencia de algunos nódulos calcificados, benignos. Esqueleto torácico sin evidencia lesiones óseas traumáticas ni destructivas. Cambios degenerativos en columna dorsal. Pequeñas hernias de Bochdalek bilaterales, con contenido adiposo. Aumento difuso del tamaño de la glándula tiroides.
Impresión: Examen sin evidencia de tromboembolismo pulmonar. Pequeño nódulos pulmonares, inespecíficos. Adenopatías paracisurales derechas, de naturaleza indeterminada. Leve ateromatosis calcificada aórtica. Bocio